TOMOGRAFÍA COMPUTADA DE TÓRAX
DESCRIPCIÓN DE HALLAZGOS: Examen técnicamente adecuado, con buena opacificación de la arteria pulmonar y sus ramas. Defectos de llene endoluminales compatibles con trombos de aspecto agudo, en ramas subsegmentarias de los segmentos basal anterior, lateral y posterior del LID. Tronco de la arteria pulmonar de 26 mm de diámetro. Cámaras cardiacas de tamaño conservado, con relación VD/VI < 1. Grandes vasos mediastínicos sin alteraciones. Como variante anatómica se aprecia la segmento común de la arteria carótida izquierda del tronco braquiocefálico. Ateromatosis cálcica aórtica y de vasos supraaórticos. No se observan linfonodos mediastínicos aumentados de tamaño. Superficies pleurales y pericardio sin alteraciones. Árbol traqueo-bronquial principal permeable. No se observan imágenes de condensación ni nódulos. Patrón reticular en el aspecto posterior de ambos lóbulos inferiores dado por hipoinsuflación. Nódulos centrolobulillares escasos en el segmento anterior del lóbulo inferior izquierdo. Atelectasia subsegmentaria lingular. Tiroides de aspecto heterogéneo y pequeño nódulo en lóbulo tiroideo derecho de 5 mm. Sonda enteral avanzada al estómago. Esqueleto torácico sin lesiones traumáticas ni infiltrativas evidentes. Incidentalmente se aprecian cambios degenerativos de la articulación glenohumeral derecha, sin cambios.
IMPRESIÓN: Tromboembolismo pulmonar agudo de ramas subsegmentarias del LID, sin signos de sobrecarga del VD. Atelectasia subsegmentaria lingular. Escasos nódulos centrolobulillares en el segmento anterior del LSI, que pueden estar en contexto inflamatorio. Ateromatosis aórtica y de vasos supraaórticos. Nódulo tiroideo a derecha, sin cambios.